TC DE TÓRAX

HALLAZGOS:
Tráquea y árbol bronquial principal permeables. Se mantienen las focos de condensación, algunos de ellos cavitados, otros heterogéneos, prácticamente de iguales características y número. Derrame pleural bilateral de similar cuantía, aunque se han resuelto los contornos convexos que sugerían loculación a derecha. Cambios post quirúrgicos de recambio valvular tricuspídeo, no se observan signos de hemopericardio. Se ha delimitado un pequeña colección alargada paracardíaca superior derecha de 12 mm de espesor con densidad de liquido, a la altura del arco aórtico, sin burbujas de gas ni cambios inflamatorios adyacentes, posiblemente residual postquirúrgica. Resto sin cambios significativos.